TC de tórax
Hallazgos: Vía aérea principal permeable. No se observa focos de condensación ni nódulos de aspecto sospechoso. Bandas atelectásicas bibasales. Derrame pleural laminar bilateral, algo mayor a derecha. Grandes vasos mediastínicos permeables y de calibre normal. Corazón de tamaño normal. No se observa derrame pericárdico. Engrosamiento parietal asimétrico del esófago en el tercio medio, a la altura de la arteria pulmonar derecha, determina obliteración del lumen a este nivel y se acompaña de algunos linfonodos adyacentes levemente aumentados de tamaño hasta 5 mm. Este engrosamiento tiene una extensión cráneo caudal aproximada de 34 mm, presenta un plano de clivaje adiposo con la cara anterior de la aorta y contacta la pared posterior del bronquio fuente izquierdo, aparentemente sin comprometerlo. No se observa lesiones óseas de carácter destructivo.
Impresión: Engrosamiento parietal del esófago medio, de aspecto neoplásico, asociado a pequeñas adenopatías regionales. Derrame pleural laminar bilateral.